Descripción de hallazgos: Árbol traqueo-bronquial principal permeable, con engrosamiento bronquial difuso. Traqueocele posterolateral derecho de 30 mm de diámetro cefalocaudal, con contenido aéreo. Pulmones adecuadamente insuflados. No se aprecian focos de condensación parenquimatosa. Engrosamiento liso y nodular del intersticio intra e interlobulillar de predominio subpleural en el LSD y ambas bases pulmonares, Múltiples nódulos pulmonares bilaterales distribuidos al azar de predominio subpleural, los mayores en el LSD de 17 mm (imagen 86), de 14 mm en el LID (imagen 230) y de 8 mm LSI (imagen 107). Nódulos pleurales bilaterales de 20 y 17 mm en relación al LII, de 14 mm en relación al LSD y de 17 mm en relación al LID. Nódulos cisurales bilaterales de hasta 16 mm a derecha. No se aprecia derrame pleural. Sin derrame pericárdico. Corazón de tamaño normal. Grandes vasos mediastínicos de calibre y trayecto normales. Tenue ateromatosis aorto-coronaria. Adenopatías esofágicas hasta 35 mm, y otras de menor tamaño pericárdicas, prevascular y paratraqueales derechas, e hiliares bilaterales. Acuñamiento anterior de aproximadamente 25% del cuerpo vertebral de L1. No se reconocen lesiones infiltrativas en el esqueleto torácico. Hígado heterogéneo y aumentado de tamaño, con múltiples lesiones focales hipodensas y numerosas adenopatías retroperitoneales. Hernia hiatal por deslizamiento.
Impresión: Múltiples nódulos pulmonares y pleurales bilaterales, asociados a adenopatías mediastínicas, hiliares y retroperitoneales bilaterales, y engrosamiento intersticial bilateral de predominio subpleural sugerentes de metástasis pulmonares y linfangitis carcinomatosa. Múltiples lesiones focales hepáticas hipodensas que pueden corresponder a metástasis. Fractura por aplastamiento del cuerpo de L1.